Informe de TC de tórax
Hallazgos: Árbol traqueo-bronquial principal permeable. Pulmones adecuadamente insuflados, sin imágenes de condensación. Opacidades reticulares periféricas de predominio basal, sin cambios significativos. No se observan nódulos sospechosos. Nódulo calcificado de 2 mm en segmento apico-posterior izquierdo (imagen 73), sin cambio. Superficies pleurales y pericardio sin alteraciones. Corazón de tamaño normal. Grandes vasos mediastínicos de calibre y trayecto normal. No se observa linfonodos mediastínicos aumentados de tamaño. Lesiones óseas líticas vertebrales y en séptimo arco costal posterior izquierdo sin cambios significativos respecto a estudio previo.
Impresión: Examen sin evidencia de metástasis pulmonar. Lesiones óseas sin cambios.